Antecedentes clínicos: Obs Enfermedad pulmonar intersticial.
Descripción de hallazgos: Tráquea y bronquios permeables. No se observan focos de condensación o nódulos mayores de 5 mm. Banda atelectásicas subsegmentarias bibasales. No se observa derrame pleural. Vía venosa con extremo en vena cava superior. Arteria pulmonar de calibre conservado. Arco aórtico a derecha. Placas de ateroma en la pared aórtica y arterias coronarias. Corazón de tamaño normal. No se observan adenopatías hiliares o mediastínicas. Pequeños nódulos suprarrenales con aspecto de adenomas. Estructura ósea con lesiones líticas Osteopenia y lesiones óseas líticas concordante con el antecedente de mieloma.
Impresión: Banda atelectásicas bibasales. Arco aórtico a derecha. Osteopenia y lesiones óseas líticas.